Descripción de hallazgos: Árbol traqueo-bronquial principal permeable. Pulmones sin imágenes de condensación. Algunos quistes pulmonares bilaterales, posiblemente enfisematosos. Nódulos pulmonares bilaterales menores a 4 mm, en su mayoría calcificados. Nódulo 6 mm en el segmento basal anterior del lóbulo inferior derecho (imagen 291). Nódulo de 5 mm en el segmento basal anteromedial del lóbulo inferior izquierdo (imagen 271). Superficies pleurales y pericardio sin alteraciones. Corazón de tamaño normal. Grandes vasos mediastínicos de trayecto normal. El tronco de la arteria pulmonar es de calibre normal. La aorta ascendente mide 38 mm. Placas de ateroma parcialmente calcificadas parietales aórticas. No se observa linfonodos mediastínicos aumentados de tamaño. Linfonodos hiliares izquierdos calcificados. Esqueleto torácico sin lesiones traumáticas ni infiltrativas evidentes. Lesión de estirpe lipomatosa de 22 mm en el músculo redondo mayor derecho.
Impresión: Nódulos pulmonares bilaterales de naturaleza indeterminada. Ateromatosis aórtica. Lesión de estirpe lipomatosa en el músculo redondo mayor derecho, posiblemente lipoma.